Tomografía computada de tórax
Descripción de hallazgos: Árbol traqueo-bronquial principal permeable. Leve dilatación bronquial cilíndrica bibasal. No se observa nódulos sospechosos ni focos de condensación. No se observa derrame ni engrosamientos pleurales. Superficies pleurales y pericardio sin alteraciones. Corazón de tamaño normal. Ateromatosis coronaria. Stent en arteria circunfleja. Grandes vasos mediastínicos de trayecto y calibre normal. Ateromatosis aortica. No se observan linfonodos mediastínicos aumentados de tamaño. Esqueleto torácico sin lesiones de aspecto agresivo. Hemangioma de cuerpo vertebral de T12. Foco de enostosis de 7 mm en arco posterior de 5° costilla izquierda. Hernia hiatal por deslizamiento. Quistes renales izquierdos de hasta 8 cm.
Impresión: Ateromatosis aortocoronaria. Hernia hiatal.